TC DE TÓRAX

HALLAZGOS:
Ascenso del hemidiafragma derecho. Árbol traqueobronquial principal permeable. Leve enfisema centrolobulillar. Parénquima pulmonar sin imágenes de condensación ni nódulos sospechosos. Superficies pleurales y pericardio sin alteraciones. Corazón de tamaño normal. Grandes vasos mediastínicos de trayecto y calibre normales. No se observa linfonodos mediastínicos aumentados de tamaño. No se aprecia lesiones óseas traumáticas ni destructivas. Incidentalmente se aprecia una lesión redondeada en el proceso uncinado del páncreas que protruye hacia el lumen duodenal y determina dilatación de la vía biliar intra y extrahepática con vesícula distendida, dilatando a la vez el conducto de Wirsung observándose atrofia del cuello, cuerpo y cola pancreática.

IMPRESIÓN DIAGNÓSTICA:
Enfisema leve. Lesión de aspecto neoplásico del proceso uncinado del páncreas que determina dilatación de la vía biliar intra y extrahepática y el conducto Wirsung.